ANTECEDENTES: Neoplasia gástrica. Control. Comparación: Tomografía de 1 de agosto de 1019.
HALLAZGOS: Tráquea y bronquios permeables. Persisten imágenes nodulares de impactación mucosa en el segmento anterior del lóbulo superior derecho, similares al estudio previo, Ha aumentado de densidad una pequeña imagen nodular con atenuación en vidrio esmerilado medial, de aspecto inflamatorio. No se observan nódulos sospechosos. Pleural normal. Vía venosa en vena cava superior. Aorta torácica y arteria pulmonar de calibre conservado. Corazón normal. Ganglios mediastínicos superiores aumentados de tamaño, sin cambios, homogéneos y bien delimitados. Esófago normal. Estructura ósea sin lesiones. Nódulo tiroideo izquierdo sin cambios. Pared torácica sin hallazgos.
IMPRESIÓN DIAGNÓSTICA: Impactación mucosa y signos inflamatorios en el segmento anterior del lóbulo superior derecho, similar al estudio anterior. Ganglios mediastínicos superiores levemente aumentados de tamaño, sin variaciones.